Informe de TC de tórax
Hallazgos: Árbol tráqueo-bronquial principal permeable. Grandes vasos mediastínicos de trayecto y calibre normal. Aorta descendente con placa ateroma excéntrica, no calcificada, a nivel de la crura diafragmática. Pulmones hipoinsuflados, sin sombras de condensación ni nódulos. Imágenes aisladas de enfisema centrolobulillar. No se observa derrame pleural. No se observa linfonodos mediastínicos aumentados de tamaño. Corazón de tamaño normal. Cambios degenerativos articulares en columna dorsal.
Impresión: Sin evidencias de diseminación intratoracica.